Informe de TC de tórax
Descripción de hallazgos: Árbol tráqueo bronquial principal permeable. Tubo orotraqueal con extremo distal a 8 cm de la carina. Corazón de tamaño normal. Leve derrame pericárdico, con un bolsillo mayor de 10 mm. Aorta y ramas supra aórtica principales permeables, de calibre normal. No se observan adenopatías mediastínicas. En relación a suturas metálicas de esófago - yeyuno anastomosis se identifican dos burbujas áreas en situación extra luminal, sin colecciones mediastínicas evidentes, sólo leve cantidad de líquido, sin embargo hay un tubo de drenaje en la zona. Leve derrame pleural bi basal con atelectasias pasivas de los segmentos dependientes. No identifico signos de neumotórax. Sonda naso enteral con extremo distal en asa de yeyuno. Vía venosa subclavia derecha con extremo distal en vena cava superior.
Impresión: Cambios post quirúrgicos de esófago yeyuno anastomosis con evidencias de pequeñas burbujas aéreas extra luminales. Leve derrame pleural bilateral. Atelectasias pasivas bi basales. Leve derrame pericárdico. Tubo traqueal en situación alta.